TC de tórax
Hallazgos: Tráquea y vía aérea central permeables. Pulmones bien insuflados, sin imágenes de condensación. Nódulo subpleural de 3 mm en segmento lateral del lóbulo medio. Otra imagen alargada que parece corresponder a impactación mucosa bronquial en el segmento lingular inferior. No observo áreas de condensación. La aorta y la arteria pulmonar son de calibre normal, permeables. No hay derrame pleural ni pericárdico. En la estructura ósea no se ven lesiones significativas.
Impresión: Pequeño nódulo pulmonar de aspecto indeterminado.